Descripción de hallazgos:
Examen limitado por artefacto de movimiento respiratorio. Vía aérea principal permeable. Persiste condensación y atelectasia de gran parte de los lóbulos inferiores, que no ha variado significativamente respecto a examen previo. Derrame pleural bilateral moderado, con densidad líquida, izquierda de leve mayor cuantía que en examen previo. En este lado presenta algunos signos de tabicación y se observan adherencias de la pleura visceral. No se observa neumotórax. Estructuras del mediastino sin variaciones. Catéter central derecho con extremo en vena cava superior. Sonda enteral avanzada en abdomen. Linfonodos mediastínicos menores de 10 mm.

Impresión diagnóstica:
Condensación y atelectasia de los lóbulos inferiores sin variaciones significativas. Derrame pleural bilateral moderado, a izquierda de leve mayor cuantía y con algunos signos de tabicación.